Antecedentes clínicos:
Descartar tromboembolismo pulmonar. Se cuenta con exámenes previos, último de mayo de 2017.

Hallazgos:
Adecuado contraste de la arteria pulmonar y sus ramas. No se observa defectos de llene compatibles con trombos. Tronco arterial pulmonar de calibre normal. Corazón aumentado de tamaño, por crecimiento de las cámaras izquierdas. Aumento de grosor de la pared del VI. No se observa derrame pericárdico. Calcificaciones en arterias coronarias. Aorta torácica de calibre conservado, con calcificaciones parietales, así como en el origen de los troncos supraaórticos. No se observa adenopatías mediastínicas, hiliares ni axilares. Algunos linfonodos mediastínicos e hiliares calcificados. Pequeña hernia hiatal por deslizamiento. No se observa derrame pleural, superficie pleural lisa. Ascenso del hemidiafragma derecho. Vía aérea principal permeable, con algunas secreciones en la tráquea y en el bronquio fuente derecho. Bronquiectasias cilíndricas en la língula, lóbulo medio y lóbulos inferiores. La língula presenta disminución de volumen. No se observa focos de condensación. Bandas parenquimatosas periféricas en las bases pulmonares. Nódulo pulmonar parcialmente calcificado de 8 mm en el segmento basal anterior del lóbulo inferior derecho. Pequeños nódulos de 2 mm en el segmento apical del lóbulo superior derecho y en el segmento superior del lóbulo inferior derecho, sin cambios. No han aparecido otros nódulos. Esqueleto torácico sin lesiones destructivas.

Impresión diagnóstica:
Sin evidencias de tromboembolismo pulmonar. Bronquiectasias bilaterales. Atelectasia cicatricial lingular parcial. Pequeños nódulos pulmonares derechos estables. Dilatación e hipertrofia ventricular izquierda. Ateromatosis aortocoronaria.